Descripción de hallazgos: Árbol traqueo bronquial principal permeable. Pulmones adecuadamente insuflaldos. No se observan focos de condensación. Persiste nódulo en el segmento superior del lóbulo inferior derecho, de 6 mm (imagen 63/185) con aspecto de linfonodo intrapulmonar, sin cambios. Superficies pleurales y pericárdicas sin alteraciones. Corazón de tamaño normal. Grandes vasos mediastínicos de trayecto y calibre conservado. No se observa linfonodos mediastínicos aumentados de tamaño. Esqueleto óseo sin evidencias de lesiones destructivas ni traumáticas.
Impresión diagnóstica: Nódulo pulmonar derecho de aspecto benigno, estable.